Informe de TC de tórax
Antecedentes clínicos: Obs complicación abdominal.
Descripción de hallazgos: Leve derrame pleural bilateral simétrico, sin signos de loculación. Atelectasia en los lóbulos inferiores en relación al derrame. No se observan focos de condensación. Vía venosa en vena cava superior. Aorta torácica y arteria pulmonar de calibre conservado. Corazón de tamaño normal. Linfonodos hiliares y mediastínicos sin alteraciones. Estructura ósea sin lesiones destructivas o infiltrativas.
Impresión diagnóstica: Leve derrame pleural bilateral y atelectasia en lóbulos inferiores en relación al derrame.